Hallazgos: Examen técnicamente adecuado, con buena opacificación de la arteria pulmonar y sus ramas. No se observan defectos de llene en el árbol arterial pulmonar compatibles con trombos. Tronco de la arteria pulmonar de 31 mm de diámetro, dilatación relativa de algunas de sus ramas en ambos pulmones, ya vistas en examen previo. Cámaras cardiacas de tamaño conservado, con relación VD/VI < 1. Resto de grandes vasos mediastínicos sin alteraciones. No se observan linfonodos mediastínicos aumentados de tamaño. Pericardio sin alteraciones. Árbol traqueo-bronquial principal permeable. Focos de relleno alveolar en los segmentos basales posteriores de ambos lóbulos inferiores, de mayor magnitud a derecha, se mayor cuantía que en examen previo, asociado a moderado derrame pleural bilateral.con algunas atelectasias subsegmentarias bibasales. Esqueleto torácico sin lesiones traumáticas ni infiltrativas evidentes.
Impresión: Examen sin evidencias de tromboembolismo pulmonar. Aumento de calibre de la arteria pulmonar que puede estar en contexto de hipertensión pulmonar. Focos de relleno alveolar bilaterales de mayor cuantía que en examen previo, asociados a derrame pleural moderado.